TC DE TÓRAX

HALLAZGOS:
Tráquea y bronquios fuentes de calibre normal, permeables. No se identifican linfonodos mediastínicos, hiliares ni axilares aumentados de tamaño. Corazón de tamaño normal. Estructuras vasculares mediastinicas de calibre conservado. Pequeñas placas ateromatosas calcificadas en aorta y en arterias coronarias. Volúmenes pulmonares conservados. Pequeño nódulo de 2,5 mm en el segmento superior del lobulo inferior izquierdo. Pequeño quiste con contenido aéreo en el segmento basal posterior del lobulo inferior derecho.